Tomografía computada de tórax

Descripción de hallazgos:
Adecuado contraste de la arteria pulmonar y sus ramas, no se observa defectos de llenado sugerentes de trombos. El tronco arteria pulmonar mide 29 mm. Corazón levemente aumentado de tamaño a expensas de las aurículas, aumento de grosor de las paredes del VI. No se observa derrame pericárdico. Atelectasia parcial de los lóbulos inferiores. No se observa linfonodos mediastínicos mayores de 10 mm. Lesiones osteolíticas ya descritas en húmero proximal derecho, en cuerpos vertebrales dorsales superiores, en el quinto y noveno arcos costales anteriores izquierdos asociadas a importante componente de partes blandas. Vía aérea principal permeable, con secreciones en la tráquea. Secuelas de fracturas costales posteriores izquierdas y en clavícula derecha. Atrofia muscular escapular y de la pared torácica a derecha. El resto del estudio sin cambios significativos que consignar.